Hallazgos:
Árbol traqueo-bronquial principal permeable. Retículo periférico asociado a escasas bronquiectasias por tracción y algunas bronquiolectasias. No se observa panalización. Algunos focos de vidrio esmerilado parcheado en los lóbulos superiores y en menor medida en el lóbulo inferior izquierdo. No se identifica imágenes de condensación. Algunos nódulos pulmonares bilaterales, la mayoría calcificados. Superficie pleural y pericardio sin alteraciones. Corazón de tamaño conservado, con adelgazamiento de la pared apical del VI. Calcificación de arterias coronarias. Grandes vasos mediastínicos de trayecto conservado. Calcificaciones del arco aórtico y aorta descendente. Algunos linfonodos mediastínicos e hiliares calcificados. No se identifica adenopatías mediastínicas según criterio de tamaño. No se observa lesiones óseas destructivas. Prótesis metálica en hombro derecho. Glándula tiroides aumentada de tamaño, con nódulos bilaterales. Dilatación de la vía biliar intra y extrahepática, mide 9 mm en el colédoco. Linfonodos calcificados retroperitoneales. Quistes de aspecto simple renales bilaterales.

Impresión:
Enfermedad pulmonar intersticial difusa con elementos de fibrosis, con patrón de probable UIP. El vidrio esmerilado pudiera corresponder a cuadro inflamatorio sobreagregado o a fibrosis. Ateromatosis aortocoronaria. Bocio nodular.